Hallazgos: Sospecha de tromboembolismo pulmonar. Hallazgos. Adecuado contraste de la arteria pulmonar y sus ramas. Defectos de llene centrales y dilatación en ramas para los segmentos basal posterior del lóbulo inferior derecho, basal anteromedial del lóbulo inferior izquierdo y ramas subsegmentarias en lóbulo inferior izquierdo compatibles con trombos. Se observa pequeños trombos y defectos lineales en ramas segmentarias del lóbulo inferior derecho y en una rama subsegmentaria de la língula, con disminución de calibre del vaso, que impresiona de aspecto crónico. El tronco arterial pulmonar mide 31 mm. Cámaras cardíacas de tamaño normal, no se observa derrame pericárdico. No se observaron adenopatías ni derrame pleural. Vía aérea principal permeable. No se observa focos de condensación ni nódulos pulmonares sospechosos. Sin lesiones óseas de carácter destructivo.
Impresión: Tromboembolismo pulmonar segmentario y subsegmentario bilateral de aspecto agudo. Signos de tromboembolismo pulmonar crónico en la língula y lóbulo inferior derecho. Leve dilatación del tronco de la arteria pulmonar.